TC DE TÓRAX
DESCRIPCIÓN DE HALLAZGOS: Persiste sin cambios significativos la leve dilatación de la raíz aórtica y de la porción proximal de la aorta ascendente. No se observa dilatación ni estenosis en los restantes segmentos de la aorta torácica. Placas de ateroma hipodensas en aorta descendente. Medidas de la aorta: Segmento Medida (mm) Anillo valvular aórtico 31 x 24 Porción sinusal 39 x 42 x 47 Unión sino-tubular 36 x 40 Aorta ascendente proximal 40 x 42 Aorta ascendente distal 37 Arco aórtico transverso 33 Arco aórtico distal 32 Istmo 30 Aorta descendente 29 Tronco de la arteria pulmonar de calibre normal, mide 23 mm de diámetro. Corazón de tamaño normal. Ateromatosis coronaria. Linfonodos mediastínicos de tamaño normal. Superficies pleurales y pericardio sin alteraciones. Árbol traqueo-bronquial principal permeable. No se observa imágenes de condensación ni nódulos sospechosos. Pequeña hernia hiatal. Esqueleto torácico sin lesiones traumáticas ni infiltrativas. Espondilosis dorsal.
IMPRESIÓN DIAGNÓSTICA: Leve dilatación de la raíz aórtica y de la aorta ascendente proximal, estable. Ateromatosis aortocoronaria.